Informe de TC de tórax
Hallazgos: Árbol traqueobronquial principal permeable. Pulmones hipoinsuflados, con disminución de volumen del pulmón derecho. Foco de condensación y atelectasia redondeada de gran parte del lóbulo inferior derecho. Bandas atelectásicas subsegmentarias basales bilaterales y lingular izquierda. Derrame pleural derecho de densidad heterogénea, loculado hacia la región anterior, asociado a engrosamiento pleural difuso y finas calcificaciones, también difusas, de predominio posterior. Grandes vasos mediastínicos de calibre normal. Placas de ateroma mixtas aórticas y arterias coronarias. Pericardio sin alteraciones. Corazón aumentado de tamaño, con crecimiento de las aurículas. Linfonodos mediastínicos paratraqueales superiores bilaterales, prevasculares, paraaórticos y mamarios internos izquierdos aumentados de tamaño hasta 11 mm, algunos calcificados. Esqueleto torácico sin lesiones destructivas. Signos de daño hepático crónico con severa ascitis. Calcificación en glándula suprarrenal izquierda.
Impresión: Extenso derrame pleural derecho, con signos de loculación. /addendum 23-Jul-14 Addendum creado por [NOMBRE] Addendum: En IMPRESIÓN TOMOGRÁFICA además debe decir: Masa del lóbulo inferior derecho con aspecto de atelectasia redonda. Engrosamiento pleural difuso con calcificaciones a derecha, ¿secuelar? Linfonodos mediastínicos levemente aumentados de tamaño. Cardiomegalia. Ateromatosis cálcica aórtica y de arterias coronarias.